Tomografía computada de tórax

Hallazgos:
Tráquea y bronquios principales permeables. No se observan imágenes de condensación. Nódulo sólido de 6 mm en el segmento lateral del lóbulo inferior izquierdo (imagen 196). Opacidad nodular en vidrio esmerilado en segmento lateral del lóbulo medio (imagen 164). Nódulo parcialmente calcificado de 3 mm en el segmento posterior del lóbulo inferior derecho. Pericardio sin alteraciones. No se observa derrame pleural. Grandes vasos mediastínicos de calibre y trayecto conservados. Placas calcificadas en aorta y arteria subclavia izquierda. Corazón de tamaño normal. Escasas calcificaciones en vasos coronarios izquierdos. No se observan adenopatías mediastínicas aumentadas de tamaño. linfonodos paracardíaco levemente aumentados de tamaño. Esqueleto torácico sin lesiones de aspecto infiltrativas evidentes. Bloque vertebral C6-C7 Numerosas lesiones focales hepáticas ya conocidas en estudio de RM, compatibles con implante secundario.

Impresión:
Pequeños nódulos pulmonares de naturaleza indeterminada. Leve ateromatosis aorto-coronaria y de vasos supraaórticos.